Informe de TC de tórax
Hallazgos: Vía aérea principal permeable. No se observa imágenes de condensación. Bandas atelectásicas de aspecto cicatricial en el lóbulo superior derecho sin cambios. Pequeños nódulos pulmonares bilaterales de hasta 3 mm que no han variado en número y tamaño respecto a exámenes previos. Pequeña imagen quística de 3 mm en el segmento anterior del lóbulo superior derecho. No se observa derrame pleural ni neumotórax. Grandes vasos mediastínicos de trayecto y calibre normales, pero son de tamaño normal. Linfonodos mediastínicos de tamaño normal. Pequeña hernia hiatal por deslizamiento. Prótesis mamarias bilaterales. Pequeñas imágenes focales hipodensas hepáticas de aspecto quístico. Leve dilatación de vía biliar intra y extrahepática. Aumento de osteosíntesis en húmero derecho. Incurvación escoliótica de columna dorsal de convexidad derecha.
Impresión diagnóstica: Pequeños nódulos pulmonares bilaterales de naturaleza indeterminada, estables en tamaño.